TC de tórax

Hallazgos:
Vía aérea principal permeable. Moderado enfisema centrolobulillar y paraseptal bilateral, con algunas bulas mediales, la mayor de 26 mm a izquierda. Leve derrame pleural bilateral. Atelectasia parcial de los lóbulos inferiores. No se observa nódulos pulmonares sospechosos. Nódulo de 5 mm en el segmento apical del lóbulo superior derecho calcificado, benigno. Grandes vasos mediastínicos de trayecto y calibre conservados. Corazón de tamaño normal. Calcificaciones en arterias coronarias, aorta y troncos supraaórticos. Catéter en vena yugular derecha con su extremo distal en la vena cava superior. Pequeña imagen hipodensa adyacente a trayecto de catéter, sugerente de trombo. Linfonodos mediastínicos de tamaño normal. Tiroides disminuida de tamaño, con algunos nódulos calcificados. Esqueleto torácico sin lesiones destructivas.

Impresión:
Leve derrame pleural bilateral. Atelectasias bibasales. Enfisema pulmonar. Pequeño trombo yugular derecho asociado a catéter. Ateromatosis cálcica aorta, coronarias y de troncos supraaórticos.